Tomografía computada de tórax
Hallazgos: Árbol tráqueo-bronquial principal permeable. Grandes vasos mediastínicos de trayecto y calibre normal. Imagen hipodensa en lumen de vena yugular izquierda. Pulmones bien insuflados, se observan múltiples zonas en vidrio esmerilado, asociados algunos focos de relleno alveolar y pequeños nódulos. No se observa derrame pleural. Asa ascendida en ubicación retroesofágica, con adecuado realce parietal y sin evidencias de colecciones asociadas. En mediastino se observan múltiples lesiones nodulares hipodensas con realce periférico, paratraqueal izquierda, carinales y subcarinales la mayor de las cuales mide 3,9 cms de eje transverso, que impresionan corresponder a adenopatías necrosadas. No se observa alteración de la atenuación del tejido adiposo adyacente ni colecciones hidroaéreas. Corazón de tamaño normal, no observo derrame pericárdico.
Impresión: Las lesiones mediastínicas, impresionan corresponder a adenopatias necrosadas, con leve componente inflamatorio. Los hallazgos descritos en pulmón derecho pudieran corresponder a compromiso secundario, menos probable compromiso infeccioso. Defecto de llene en lumen de la vena yugular izquierda sugerente de trombo, se sugiere estudio dirigido con eco doppler cervical.